Hallazgos:
Examen técnicamente adecuado, con buena opacificación de la arteria pulmonar y sus ramas. No se observan defectos de llene en el árbol arterial pulmonar compatibles con trombos. A nivel de la arteria interlobar inferior derecha se observa una densidad liquida que rodea y comprime la arteria. Corazón aumentado de tamaño, con relacion VD/VI menor a 1. Marcapasos bicameral en región pectoral izquierda, con extremo distal de electrodos en la aurícula y ventrículo izquierdos. No se observa derrame pericárdico. Ateromatosis coronaria. Tronco de la arteria pulmonar de 35 mm de diámetro. Resto de los grandes vasos mediastínicos de calibre conservados. Ateromatosis aórtica. No se observan linfonodos mediastínicos aumentados de tamaño. Leve a moderado derrame pleural bilateral. Árbol traqueo-bronquial principal permeable. No se observan focos de condensación ni nódulos sospechosos. Atelectasias pasivas bilaterales. Fractura por aplastamiento del quinto, séptimo, octavo, decimo y doceavo cuerpos vertebrales, de aspecto no recientes. Cambios degenerativos dorsales. Hernia hiatal.

Impresión diagnóstica:
Examen sin evidencias de tromboembolismo pulmonar evidentes. Controlar. Cardiomegalia. Leve a moderado derrame pleural bilateral. Dilatación del tronco de la arteria pulmonar, sugerente de hipertensión pulmonar. Fracturas por aplastamiento de cuerpos vertebrales según lo descrito.